Hallazgos:
Árbol tráqueo-bronquial principal permeable. No se observan imágenes de condensación. Nódulo calcificado en segmento basal posterior del lóbulo inferior izquierdo sin cambios, de aspecto benigno. No se observan nódulos de aspecto sospechoso. Patrón reticular basal del lóbulo inferior derecho, de menor cuantía que en examen previo. Enfisema centrolobulillar y paraseptal leve principalmente en lóbulos superiores con algunas bulas en ambos ápices sin cambios. Superficies pleurales y pericardio sin alteraciones. Reservorio de quimioterapia de tejido subcutáneo del pectoral derecho con su extremo distal en vena cava superior. No se observan linfonodos mediastínicos aumentados de tamaño. Lesión hipodensa de 5 mm en vértebra T4 sin cambios. No se observan lesiones óseas traumáticas ni destructivas en esqueleto torácico.

Impresión:
Examen sin evidencias de diseminación de tumor conocido. Enfisema paraseptal y centrolobulillar, sin cambios.